Tomografía computada de tórax

Hallazgos:
En el territorio vascular pulmonar no se observan defectos de llene que sugieran trombos. El tronco de la arteria pulmonar es de calibre normal. Corazón de tamaño normal. La relación VD - VI es menor de 1. Aorta torácica de trayecto y calibre normal. Corazón de tamaño normal. No se observan linfonodos hiliares o mediastínicos aumentados de tamaño. Tráquea y bronquios permeables, de calibre normal. Parénquima pulmonar sin focos de condensación o nódulos sospechosos. Derrame pleural marginal izquierdo. Estructura ósea sin lesiones destructivas.

Impresión:
Examen sin hallazgos sugerentes de tromboembolismo pulmonar. Derrame pleural marginal izquierdo.